TOMOGRAFÍA COMPUTADA DE TÓRAX

HALLAZGOS:
Tráquea y bronquios principales permeables, de calibre conservado. Corazón de tamaño normal. No se identifica derrame pericárdico. Aorta y ramas supra-aórticas principales permeables, de calibre conservado. No se identifican adenopatías mediastínicas. En el parénquima pulmonar no se identifican signos de condensación ni nódulos. No se observa derrame pleural ni neumotórax.

IMPRESIÓN DIAGNÓSTICA:
Control de cáncer de cuello uterino sin signos de diseminación macroscópica intra-torácica.